Hallazgos: Examen con buena opacificación de la arteria pulmonar y sus ramas, limitado por artefacto generado por elementos metálicos en columna torácica. No se observan defectos de llene en el árbol arterial pulmonar compatibles con trombos. Tronco de la arteria pulmonar de 28 mm de diámetro. Cámaras cardiacas de tamaño conservado, con relación VD/VI < 1. Ateromatosis calcica coronaria. Ateromatosis calcica de la aorta toracica, la que se aprecia marcadamente elongada, sin evidenciar placas ulceradas ni imágenes de disección evidentes.Resto de grandes vasos, con características conservadas. No se observan linfonodos mediastínicos aumentados de tamaño. Superficies pleurales y pericardio sin alteraciones. Árbol traqueo-bronquial principal permeable. Campos pulmonares sin imágenes de condensación ni nódulos mayores a 5 mm. Bandas atelectasicas segmentarias de los segmentos basales izquierdos.
Impresión: Examen sin evidencias de tromboembolismo pulmonar ni sindrome aortico agudo. Ateromatosis calcica aortica y coronaria.